Informe de TC de tórax

Hallazgos:
Arbol traqueo-bronquial principal permeable. No hay focos de condensación. Nódulo sólido calcificado de 5 mm ubicado en segmento basal ántero-medial izquierdo. Pequeña condensación periférica y banda atelectásica en el segmento posterior del lóbulo superior derecho. Superficies pleurales y pericárdicas sin alteraciones. No hay derrame pleural. Silueta cardíaca de tamaño normal. Grandes vasos mediastínicos son de calibre y trayecto conservado. Aorta ascendente mide 32 mm, aorta descendente 20 y tronco arterial pulmonar 27 mm. No se observan linfonodos mediastínicos aumentados de tamaño. Además se observan varios linfonodos calcificados. No se observan adenopatías supraclaviculares o axilares.

Impresión:
Pequeña condensación periférica y banda atelectásica en el LSD.